DESCRIPCIÓN DE HALLAZGOS:
Grandes vasos mediastínicos de calibre normal, en especial, no se observa dilatación de la aorta ni imágenes sugerentes de disección. Ateromatosis aórtica marginal mixta, sin estenosis significativa. No se observan defectos de llene en el árbol arterial pulmonar compatibles con trombos evidentes. No se identifica linfonodos mediastínicos aumentados de tamaño. Superficies pleurales lisas. No se observa derrame pleural. Árbol traqueo-bronquial principal permeable. Pulmones adecuadamente insuflados, sin imágenes de condensación ni nódulos sospechosos. Esqueleto torácico sin lesiones destructivas. Dilatación de la vía biliar de hasta 14 mm en el hilio, de causa no evidente. Lesiones hepáticas quísticas de aspecto simple de hasta 36 mm.

IMPRESIÓN:
Examen sin signos de síndrome aórtico agudo. Ateromatosis aórtica. Dilatación de la vía biliar, de causa no evidente.